TC de tórax

Hallazgos:
Se logra adecuado contraste a nivel de arteria pulmonar y ramas segmentarias. Trombo en rama subsegmentaria del segmento posterior del lóbulo superior derecho, del segmento apicoposterior del lóbulo superior izquierdo, de los segmentos basales posteriores de ambos lóbulos inferiores. Arteria pulmonar a nivel de la bifurcación de calibre normal, mide 25 mm de diámetro. Resto de grandes vasos mediastínicos de trayecto y calibre normales. Vasos arteriales supraaórticos de trayectos elongados. Ateromatosis aórtica. Cámaras cardiacas de tamaño normal, sin desviación de septo y con relación VD/VI menor a 1. Árbol tráqueo-bronquial principal permeable. Pulmones sin imágenes de condensación ni nódulos mayores de 5 mm. Atelectasias subsegmentarias en lóbulos inferiores. No se observa derrame pleural. No se observa linfonodos mediastínicos aumentados de tamaño. Nódulo tiroideo del lóbulo derecho de 5 mm.

Impresión:
Tromboembolismo pulmonar bilateral, sin signos de sobrecarga ventricular derecha. Ateromatosis aórtica. Atelectasias subsegmentarias bibasales. Nódulo tiroideo derecho.